Tomografía computada de tórax

Hallazgos:
Cambios cicatriciales en los lóbulos superiores sin variaciones. No se observan focos de condensación ni nódulos sospechosos. No se observa derrame pleural. Grandes vasos mediastínicos y corazón sin cambios. En el mediastino persisten algunos linfonodos levemente aumentados de tamaño, sin cambios al comparar con estudio previo. También se observan algunos linfonodos supraclaviculares izquierdos de mayor tamaño que lo habitual, sin variaciones. No se observa lesiones óseas destructivas.

Impresión:
Linfonodos mediastínicos y supra claviculares izquierdos aumentados de tamaño, sin cambios, al comparar con estudio previo.